Informe de TC de tórax
Hallazgos: Árbol tráqueo-bronquial principal permeable, con defectos de llene luminales, que se movilizaron en adquisiciones post tos. Enfisema paraseptal y panacinar de predominio en lóbulos superiores, asociado a patrón reticular y bronquiloectasias por tracción hacia las bases, con áreas parchadas de panalización. Nódulo pulmonar sólido de 11 mm, de contornos bien definidos, en el lóbulo inferior derecho. No se observa derrame pleural ni neumotórax. Grandes vasos mediastínicos de trayecto y calibre normal. Placas de ateroma calcificadas en arco aórtico y del origen de la arteria subclavia izquierda. Cámaras cardíacas de tamaño normal. No se observa derrame pericárdico. Linfonodos paratraqueal derecho y subaórtico de 7 mm
Impresión: Enfisema y fibrosis pulmonar. Nódulo pulmonar sólido, sin cambios con respecto a examen previo. Ateromatosis cálcica aórtica y del origen de la arteria subclavia izquierda.